TC de tórax
Hallazgos: Árbol traqueo-bronquial principal permeable. Traqueostomía con extremo a 51 mm de la carina, de similar posición, cuff desinflado. Secreciones traqueales de ubicación craneal a la traqueostomía. No se observan imágenes de condensación ni nódulos sospechosos. Dos tubos pleurales derechos, sin cambios de posición. Se ha resuelto el neumotórax derecho. Derrame pleural bilateral mínimo, sin cambios. Significativa disminución de tamaño de la colección del mediastino visceral conocida, actualmente mide 44 x 27 mm en el plano axial, sin burbujas. Se ha instalado un drenaje por vía cervical baja derecha, que cursa por la colección, con su extremo distal a la altura del arco aórtico. No se observan linfonodos mediastínicos ni hiliares aumentados de tamaño. Resto del examen sin nuevos hallazgos que consignar.
Impresión: Significativa disminución de tamaño de la colección mediastínica.